Informe de TC de tórax
Descripción de hallazgos: Tráquea y bronquios principales permeables, extensas bronquiectasias varicosas y algunas quísticas comprometiendo el lóbulo medio y lóbulo inferior derecho preferentemente en su segmento basal medial, algunas muestran impactación mucosa a distal. Múltiples focos de relleno alveolar de distribución peribronquial comprometiendo ambos campos pulmonares, de mayor tamaño y más numerosos que en el control previo, destacando el de mayor tamaño en el límite entre el segmento anterior y posterior del lóbulo superior derecho, que es de base pleural y mide casi 4 cm, uno de estos focos presenta en el segmento anterior del lóbulo superior derecho cavitación central, lo que no era evidente en estudio previo. Adenopatías en el hilio pulmonar derecho, de hasta 14 mm. Y en la ventana aortopulmonar de hasta 9 mm. Aorta y arteria pulmonar de calibre normal y permeables. Corazón de tamaño normal. No hay alteraciones pericárdicas. El esófago torácico es de características normales.
Impresión diagnóstica: Múltiples focos nodulares de relleno alveolar, uno de ellos cavitado, pueden ser de origen infeccioso, el diagnostico diferencial incluye vasculitis. Respecto del estudio previo hay progresión del compromiso pulmonar y ha aparecido cavitación en una de las lesiones. Extensas bronquiectasias de lóbulo medio e inferior derechos.